Informe de TC de tórax
Hallazgos: Vía aérea principal permeable. Marcada disminución de volumen del lóbulo superior derecho con múltiples bronquiectasias quísticas y varicosas asociadas a bronquiectasias cilíndricas bilaterales de predominio basal, con engrosamiento bronquial difuso y múltiples imágenes de impactación mucosa, sin variaciones significativas. Algunos de los tapones mucosos muestran calcificación parcial. Opacidad pleuro-parenquimatosa apical izquierda, de aspecto residual, sin cambios. Mosaico de perfusión, de predominio a izquierda, de similar extensión con respecto a estudio previo. Atelectasias subsegmentarias bibasales. No se observa derrame pleural ni pericárdico. Corazón de tamaño normal. El tronco arterial pulmonar mide 30 mm de diámetro. Los restantes grandes vasos mediastínicos presentan calibre conservado. Escasa ateromatosis calcificada aórtica. No se observa linfonodos mediastínicos mayores de 10 mm Esqueleto torácico sin lesiones de aspecto agresivo.
Impresión: Bronquiectasias bilaterales asociadas a engrosamiento bronquial e imágenes de impactación mucosa, sin variaciones significativas con respecto estudio previo. Signos de bronquiolitis constrictiva, sin cambios. Leve dilatación del tronco arterial pulmonar. Atelectasia cicatricial del lóbulo superior derecho.